TC de tórax

Hallazgos:
Tubo traqueal bien situado. Tráquea y bronquios principales permeables. En ambos pulmones se observan extensas áreas de aumento de densidad en vidrio esmerilado. En los lóbulos inferiores se aprecian opacidades de relleno alveolar de distribución peribronquial y en el lóbulo inferior izquierdo de distribución periférica. Leve derrame pleural bilateral. Grandes vasos de configuración y calibre conservado. Corazón aumentado de tamaño, especialmente la aurícula derecha. Ateromatosis aórtica. No se observan linfonodos mediastínicos o hiliares aumentados de tamaño.

Impresión:
Las extensas opacidades visibles en el parénquima pulmonar, podrían corresponder a un compromiso infeccioso o distrés respiratorio. Ateromatosis aórtica. Corazón aumentado de tamaño.